TC de tórax
Hallazgos: Examen técnicamente adecuado, con buena opacificación de la arteria pulmonar y sus ramas. No se observan defectos de llene en el árbol arterial pulmonar compatibles con trombos. Tronco de la arteria pulmonar de 22 mm de diámetro. Cámaras cardiacas de tamaño conservado, con relación VD/VI < 1. Grandes vasos mediastínicos sin alteraciones. No se observan linfonodos mediastínicos aumentados de tamaño. Pericardio sin alteraciones. Leve derrame pleural derecho. Árbol traqueo-bronquial principal permeable. No se observa imágenes de condensación. Atelectasia parcial del lóbulo inferior derecho. Nódulo sólido de 4 mm en segmento superior del lóbulo inferior izquierdo. Nódulos en vidrio esmerilado de 7 y 6 mm, de los segmentos apical del lóbulo superior derecho y ápico posterior del lóbulo inferior izquierdo, respectivamente. Ascenso del hemidiafragma derecho. Esqueleto torácico sin lesiones. Múltiples lesiones hepáticas de aspecto quístico, la mayor de 14 cm ubicado en el lóbulo hepático derecho.
Impresión diagnóstica: Examen sin evidencias de tromboembolismo pulmonar. Atelectasia parcial del lóbulo inferior derecho. Nódulos pulmonares bilaterales, de etiología indeterminada, que se sugiere controlar. Lesiones hepáticas de aspecto quístico.